Hallazgos:
Árbol traqueo-bronquial principal permeable. Numerosos pequeños focos de relleno alveolar circundados por algunas imágenes de árbol en brote en todos los segmentos pulmonares. Condensación del segmento basal posterior del lóbulo inferior derecho y del lóbulo inferior izquierdo asociado a disminución del volumen en este último. Leve derrame pleural derecho. Corazón de tamaño normal. Calcificaciones en arterias coronarias. Dilatación de aorta ascendente hasta 45 mm. Algunas placas de ateroma parietales calcificadas en arco y aorta descendente. Aumento de calibre de vena ácigos. No se observan linfonodos mediastínicos aumentados de tamaño. Disminución de altura de los cuerpos vertebrales T5, T6, T8, T9, T11 y T12.

Impresión:
Focos de relleno alveolar y árbol en brote en ambos campos pulmonares que impresionan de origen infeccioso. Condensación del segmento basal posterior derecho y del lóbulo inferior izquierdo asociado a atelectasia de éste último. Leve derrame pleural derecho. Dilatación de aorta ascendente. Ateromatosis cálcica aórtica y coronaria. Fracturas vertebrales por aplastamiento.